TOMOGRAFÍA COMPUTADA DE TÓRAX
HALLAZGOS: Tráquea y bronquios permeables y de calibre normal. Severo enfisema pulmonar centro lobulillar bilateral. No se observan nódulos pulmonares. Placas de ateroma en la aorta, algunas de ellas calcificadas. La aorta ascendente mide 33 mm y la aorta descendente proximal 33 mm. La aorta descendente distal supra diafragmática mide 31 mm. El tronco de la arteria pulmonar principal mide 26 mm. Corazón de tamaño normal. Calcificaciones en arterias coronarias. Calcificaciones en la válvula aórtica y engrosamiento de los velos. Linfonodos mediastínicos de tamaño normal.
IMPRESIÓN: Severo enfisema pulmonar. Ateromatosis aórtica y de arterias coronarias. Leve dilatación de aorta descendente. Cambios degenerativos de la válvula aórtica.